Informe de TC de tórax

Hallazgos:
Examen técnicamente adecuado con contraste óptimo a nivel de la arteria pulmonar. No se observan defectos de llene intra luminales sugerentes de llene de trombosis. El tronco de la arteria pulmonar mide 24 mm. La aorta ascendente mide 29 mm. Corazón de tamaño normal, con adecuada relación VD / VI (menor 1). Pericardio fino. Árbol tráqueo bronquial principal permeable. Persisten tenues imágenes de relleno alveolar y vidrio esmerilado, algunas de ellas con patrón peri lobulillar sin variación significativa con respecto a examen previo. Persisten cambios fibroticos de predominio bi basal, estable con respecto a estudio previo. No se observan imágenes nodulares de aspecto sospechoso. Superficies pleurales finas. No se observan linfonodos mediastínicos aumentados de tamaño. Esqueleto óseo torácico sin lesiones.

Impresión:
Examen sin evidencias de tromboembolismo pulmonar o signos de hipertensión pulmonar. Enfermedad pulmonar intersticial difusa con elementos de fibrosis, estable con respecto a examen previo.